TC de tórax

Descripción de hallazgos:
Tráquea y bronquios permeables, de calibre conservado. Parénquima pulmonar de estructura normal, sin focos de condensación. Nódulo de 3 mm en el segmento ápico-posterior del lóbulo superior izquierdo sin cambios. Superficies pleurales normales. Grandes vasos mediastínicos y corazón sin cambios al comparar con estudios previos. Linfonodos hiliares y mediastínicos de tamaño normal. No se observan lesiones óseas destructivas.

Impresión diagnóstica:
Nódulo pulmonar izquierdo estable al comparar con estudios previos.